TC de tórax
Hallazgos: Árbol traqueo-bronquial principal permeable. Nódulo de 9 mm en segmento apicoposterior del lóbulo superior izquierdo, calcificado (imagen 66), sin cambios respecto al estudio previo. No observo focos de condensación. Leve enfisema centrolobulillar y paraseptal. Superficie pleural y pericardio sin alteraciones. Corazón de tamaño normal. Grandes vasos mediastínicos de trayecto y calibre normal. El tronco de la arteria pulmonar mide 22 mm. No se observan linfonodos mediastínicos mayores a 10 mm. No se observan lesiones óseas de aspecto destructivo. Espondilosis dorsal, lesiones escleróticas en relación a platillos vertebrales de T11 y T12, ya visibles en estudio previo, que corresponden a nódulos de schmorl. Hernia hiatal.
Impresión: Estudio sin evidencia de diseminación torácica.